Informe de TC de tórax
Descripción de hallazgos: Dilatación de la raíz aórtica en su porción sinusal. Origen de arterias coronarias permeables. Prótesis valvular aórtica mecánica. Resto de aorta torácica de calibre y trayecto conservados en todos sus segmentos. Medidas de la aorta: Segmento Medida (mm) Anillo valvular aórtico 32 Porción sinusal 46 Unión sino-tubular 38 Aorta ascendente proximal 39 Aorta ascendente distal 41 Arco aórtico transverso 34 Arco aórtico distal 32 Istmo 32 Aorta descendente 30 Aorta infradiafragmática 29 Aorta a la altura del tronco celíaco 27 Aorta a la altura de la arteria mesentérica superior 27 Tronco de la arteria pulmonar de 24 mm de diámetro. Corazón de tamaño normal. Ateromatosis cálcica de arterias coronarias. No se observan linfonodos mediastínicos aumentado de tamaño. No se identifica derrame pleural. Pericardio sin alteraciones. Árbol traqueo-bronquial principal permeable. No se observan focos de condensación ni nódulos mayores de 4 mm. Lesión lítica con aspecto de hemangioma en el cuerpo vertebral del T8. No se observan otras lesiones óseas destructivas ni infiltrativas evidentes. Vesícula con contenido denso y burbujas de gas en su interior. No hay contacto directo de estructuras cardíacas, vasos del mediastino con la cara posterior del esternón existiendo plano de clivaje adiposo a este nivel.
Impresión: Dilatación de la raíz aórtica en su porción sinusal. Ateromatosis cálcica de arterias coronarias. Vesícula con contenido denso y burbujas de gas en su interior, compatible con colelitiasis, se sugiere caracterizar con ultrasonido.